Tomografía computada de tórax
Descripción de hallazgos: Árbol tráqueo-bronquial principal permeable. Pulmones bien insuflados, sin focos de condensación. En el segmento basal posterior izquierdo se identifica imagen quística de 10 mm, de pared algo engrosada, contactando banda atelectásica. Se observan nódulos en los siguientes segmentos: · Lateral LMD: 6 mm · Superior LID: 3 mm · Apicoposterior LSI: 3 y 4 mm · Superior LII: 6 mm No se observa derrame pleural. No se observa linfonodos mediastínicos aumentados de tamaño. Corazón de tamaño normal, sin derrame pleural. Algunas calcificaciones de las arterias coronarias. Grandes vasos mediastínicos de trayecto y calibre normal. Calcificaciones parietales aórticas y del origen de troncos supraoórticos.
Impresión: Quiste del lóbulo inferior izquierdo de aspecto cicatricial. Nódulos pulmonares bilaterales de naturaleza indeterminada, sin cambios al comparar con examen previo. Aterosclerosis aórtica y coronaria